Hallazgos: Artefacto de movimiento en las bases pulmonares. Tráquea y bronquios principales permeables. No se identifica imagen de condensación ni nódulos mayores de 5 mm. Atelectasias subsegmentarias bilaterales de predominio basal. Opacidad reticulares subpleurales basales que pudiese corresponder a fenómeno hipoventilatorio. No se observa derrame pleural ni neumotórax. Corazón de tamaño normal. Pericardio sin alteraciones. Grandes vasos mediastínicos de trayecto y calibre normal. No se observan linfonodos mediastínicos aumentado de tamaño. Esqueleto torácico sin lesiones traumáticas ni destructiva.
Impresión: Examen sin evidencia de lesiones traumáticas.